TC de tórax

Hallazgos:
Flap de disección en la aorta descendente, que se origina distal al origen de vasos supraaórticos, a aproximadamente a 10 mm del surgimiento de la arteria subclavia izquierda, con un falso lumen parcialmente trombosado que se extiende al menos hasta la aorta infrarrenal, alcanzando un diámetro máximo de 49 mm, con un punto de entrada a la altura de la carina y otro de reentrada a la altura de la vena renal izquierda, sin signos de complicación, sin cambios significativos respecto estudio previo. Ateromatosis cálcica aórtica. Pequeña dilatación sacular del arco aórtico, de 6 mm, adyacente al origen de la arteria subclavia izquierda, no presente en el estudio previo. Tronco de la arteria pulmonar de calibre normal, mide 24 mm de diámetro a nivel de la bifurcación. Corazón de tamaño normal. No se observa derrame pericárdico. Linfonodos mediastínicos de tamaño normal. Superficies pleurales sin alteraciones. No se observa derrame pleural. Árbol traqueo-bronquial principal permeable. No se observan imágenes de condensación ni nódulos sospechosos. Atelectasias subsegmentarias en la língula y segmento basal posterior del lóbulo inferior izquierdo. Esqueleto torácico sin lesiones de aspecto agresivo.

Impresión:
Disección aórtica Stanford B, con lumen falso parcialmente trombosado, sin signos de complicación actual, sin cambios significativos. Pequeña dilatación sacular del arco aórtico, de 6 mm, adyacente al origen de la arteria subclavia izquierda, no presente en el estudio previo. Ateromatosis cálcica aórtica.